HALLAZGOS:
Examen técnicamente adecuado, con buena opacificación de la arteria pulmonar y sus ramas. En el árbol arterial pulmonar se observa defecto de llene hipodenso central en el extremo distal del tronco pulmonar, justo antes de la bifurcación en las ramas lobares derechas, que se extiende a ramas segmentarias. Asimismo, se observa otro defecto de llene en el segmento proximal de la rama para la língula. Tronco de la arteria pulmonar de 23 mm de diámetro. Cámaras cardiacas de tamaño conservado, con relación VD/VI < 1. Aorta sin alteraciones. No se observa linfonodos mediastínicos aumentados de tamaño. Superficies pleurales y pericardio sin alteraciones. Árbol traqueo-bronquial principal permeable. Pulmones sin imágenes de condensación. Nódulos de 3 mm en el lóbulo medio segmento medial (imagen 182) y en el segmento anterior de lóbulo superior izquierdo (imagen 123). Atelectasias bibasales. Esqueleto torácico sin lesiones.

IMPRESIÓN:
Tromboembolismo pulmonar agudo de ramas lobares derechas y segmentarias lingulares, según lo descrito, sin signos de sobrecarga del VD. Pequeños nódulos pulmonares bilaterales de naturaleza indeterminada.